TC DE TÓRAX
HALLAZGOS: Vía aérea principal permeable. Tubo traqueal con extremo distal a 27 mm de la carina. Leve aumento de tamaño de las atelectasias parciales de los lóbulos inferiores. Ha aparecido una atelectasia del segmento apicoposterior del lóbulo superior izquierdo. No se identifica nódulos sospechosos ni derrame pleural. Tiroides levemente aumentada de tamaño. Grandes vasos mediastínicos permeables. Dilatación del tronco de la arteria pulmonar, mide 32 mm. Placas de ateroma parcialmente calcificadas parietales aórticas. Catéter subclavio derecho con extremo distal en vena cava superior. Corazón de tamaño conservado. No se observa derrame pericárdico. Linfonodos hiliares y mediastínicos de tamaño normal. Sonda enteral avanzada a abdomen. Pequeña imagen nodular de baja densidad de 10 mm el tejido adiposo mediastínico derecho, adyacente a la aorta ascendente, extrapericárdica, sin cambios. No se observa lesiones óseas infiltrativas. Extremo de catéter en las partes blandas de la región cervical inferolateral izquierda.
IMPRESIÓN: Atelectasia parcial del lóbulo superior izquierdo y atelectasias bibasales. Dilatación de la arteria pulmonar. Ateromatosis aórtica.